Tomografía computada de tórax

Descripción de hallazgos:
Árbol tráqueo-bronquial principal permeable. La aorta ascendente mide 27 mm y la descendente 23 mm. El tronco de la arteria pulmonar mide 28 mm. Pulmones bien insuflados, sin imágenes de condensación ni nódulos. Focos de aumento de densidad en vidrio esmerilado en ambos pulmones de distribución peribroncovascular y periférica, algunos con apariencia nodular, no asociado a otras alteraciones. No se observa derrame pleural. No se observa linfonodos mediastínicos aumentados de tamaño. Corazón de tamaño normal.

Impresión diagnóstica:
Loa focos de atenuación en vidrio esmerilado son inespecíficas. Podrían corresponder a focos inflamatorios.